Tomografía computada de tórax
Descripción de hallazgos: Árbol tráqueo-bronquial principal permeable. Grandes vasos mediastínicos de trayecto y calibre normal. El tronco de la arteria pulmonar mide 28 mm. Pulmones bien insuflados, sin imágenes de condensación ni nódulos. No se observa derrame pleural. No se observa linfonodos mediastínicos aumentados de tamaño. El conglomerado de adenopatías cervicales descrito en examen de marzo del 2010 ha desaparecido. Corazón de tamaño normal.
Impresión diagnóstica: Examen sin evidencia de diseminación intratoracica de su patología de base.